Informe de TC de tórax
Hallazgos: Catéter de quimioterapia izquierdo, con reservorio en la región pectoral y con su lumen distal en la vena cava superior. Árbol tráqueo-bronquial principal permeable. Grandes vasos mediastínicos de trayecto y calibre normal. El tronco de la arteria pulmonar mide 23 mm. Corazón de tamaño normal. Pulmones bien insuflados, sin focos de condensación ni nódulos mayores a 4 mm. No se observa derrame pleural ni neumotórax. Aumento de atenuación del tejido adiposo subcutáneo axilar, pectoral y en menor medida en el mediastino superior, con dilatación de venas axilar, subclavia e innominada izquierdas, asociado a un defecto de llene endoluminal parcial proximal en la vena cava superior en relación al extremo distal del catéter de quimioterapia, con extensión a la vena innominada ipsilateral. No se identifican colecciones. No se observa linfonodos mediastínicos aumentados de tamaño. Incidentalmente se identifica la vesícula sobredistendida, con engrosamiento parietal difuso de aspecto edematoso y aumento de atenuación del tejido adiposo pericolecístico.
Impresión: Signos de trombosis aguda de vena cava superior, en relación a catéter de quimioterapia, con aparente extensión a tronco braquicefálico y vena subclavias izquierdas, asociado a cambios inflamatorios en región mediastínica, pectoral y axilar ipsilateral, posiblemente edematoso. Engrosamiento parietal difuso vesicular asociada a signos de edema pericolecístico. Pueden corresponder a colecistitis aguda. Se sugiere complementar con ecografía.